Informe de TC de tórax
Descripción de hallazgos: Se compara con examen de agosto de 2018. Hallazgos. Vía aérea principal permeable. No se observa focos de condensación ni nódulos pulmonares. Pequeño quiste aéreo de pared fina subpleural en el lóbulo superior izquierdo, sin cambios. Superficie pleural lisa, sin derrame. Grandes vasos mediastínicos permeables y de calibre normal. Reservorio de quimioterapia pectoral derecho, con extremo de catéter en vena cava superior. Corazón de tamaño normal. No se observa derrame pericárdico. No se identifica adenopatías. Marcadores metálicos en la mama izquierda. No se observa lesiones óseas infiltrativas.
Impresión: Sin evidencias de diseminación secundaria.